TOMOGRAFÍA COMPUTADA DE TÓRAX

HALLAZGOS:
Examen limitado por hipoinsuflación y presencia de artefactos de movimiento respiratorio, que sin embargo logra buena opacificación de la arteria pulmonar y sus ramas. No se observan defectos de llene endovasculares en el árbol arterial pulmonar compatibles con trombos. Tronco de la arteria pulmonar de 36 mm de diámetro. Relación VD/VI < 1. Restantes vasos mediastinicos son de trayecto y calibre conservado. Ateromatosis calcificada aortoiliaca. Corazón aumentado de tamaño, con crecimiento de las cavidades derechas. No se observa derrame pericárdico. No se observan linfonodos mediastínicos aumentados de tamaño. Árbol traqueo-bronquial principal permeable. Parénquima pulmonar sin imágenes de condensación ni nódulos mayores de 5 mm. Tenues opacidades en vidrio esmerilados parcheadas difusas asociadas a engrosamiento del intersticio peribroncovascular central bilateral. Bandas atelectásicas subsegmentarias hacia los segmentos basales anteriores en forma bilateral. Derrame pleural bilateral de moderada cuantía, asociada a atelectasia pasiva de los segmentos basales y posteriores. Cambios degenerativos multisegmentarios de la columna dorsal.

IMPRESIÓN:
Examen negativo para tromboembolismo pulmonar. Dilatación del tronco de la arteria pulmonar y cardiomegalia de predominio de cavidades derechas, hallazgos que pudieran estar en contexto de hipertensión pulmonar. Derrame pleural bilateral de moderada cuantía. Tenues opacidades en vidrio esmerilado difusas y engrosamiento del intersticio peribroncovascular central, hallazgos en posible contexto de congestión pulmonar. Bandas atelectásicas subsegmentarias basales bilaterales.